Descripción de hallazgos:
Examen técnicamente adecuado, con buena opacificación de la arteria pulmonar y sus ramas. Se observa un defecto de llene intraluminal central en la rama del segmento anterior del lóbulo superior izquierdo, con un foco de relleno alveolar y vidrio esmerilado de base pleural compatible con infarto pulmonar subsegmentario. Tronco de la arteria pulmonar de 27 mm de diámetro. Cámaras cardiacas de tamaño conservado, con relación VD/VI < 1. Grandes vasos mediastínicos sin alteraciones. No se observan linfonodos mediastínicos aumentados de tamaño. Superficies pleurales y pericardio sin alteraciones. Árbol traqueo-bronquial principal permeable. Pulmones adecuadamente insuflados, con área de reticulado en los segmentos posteriores de ambos lóbulos inferiores que puede estar en contexto de decúbito. Finas bandas atelectásicas y cicatriciales basales derechas. Lesiones osteolíticas de cuerpos vertebrales de columna torácica, con principal compromiso de T8 y T7, del manubrio y cuerpo del esternón de aspecto secundario.

Impresión diagnóstica:
Tromboembolismo pulmonar agudo de rama segmentaria del lóbulo superior izquierdo con pequeño infarto pulmonar asociado, sin signos de sobrecarga ventricular. Lesiones osteolíticas de columna torácica y esternón de aspecto secundario. Correlacionar con antecedentes clínicos.